Hallazgos:
El árbol traqueo bronquial principal se observa permeable. Pequeño foco de condensación en el segmento medial del lóbulo medio. Las estructuras vasculares mediastínicas no presentan alteraciones salvo algunas placas calcificadas en las paredes del arco aórtico. No se observa linfonodos mediastínicos aumentados de tamaño. Cámaras cardiacas de tamaño normal.

Impresión:
Pequeño foco de condensación en el lóbulo medio que puede corresponder a un foco neumónico.